Informe de TC de tórax

Descripción de hallazgos:
Se logra adecuado contraste a nivel de arteria pulmonar y sus ramas segmentarias. No se identifican defectos de llene endoluminales compatibles con trombos. Arteria pulmonar de calibre normal, mide hasta 28 mm de diámetro máximo. La relación ventrículo derecho - ventrículo izquierdo es menor a 1 y no se observa desviación del tabique interventricular hacia la izquierda. Aorta toráxica y troncos arteriales supra aórticos de calibre normales y permeables. Placas ateromatosas calcificadas en arco aórtico y aorta torácica descendente. Corazón de tamaño normal, sin derrame pericardico. Árbol tráqueo-bronquial principal de calibre normal y permeable. Pulmones bien insuflados, sin signos de condensación. Nódulo de 3mm en el segmento apicoposterior del LSI. Nódulo de 2mm en el segmento anterior del LSD. No hay derrame pleural ni neumotórax. No se observa linfonodos mediastínicos mayores a 10 mm.

Impresión:
Examen negativo para tromboembolismo pulmonar actual. Pequeños nódulos pulmonares de naturaleza indeterminada. Ateromatosis cálcica de aorta torácica descendente y arco aórtico.